TOMOGRAFÍA COMPUTADA DE TÓRAX
DESCRIPCIÓN DE HALLAZGOS: Árbol traqueobronquial principal permeable. Engrosamiento parietal bronquial bilateral segmentario y subsegmentario, mayor en los lóbulos inferiores. Origen común del tronco arterial braquiocefálico y la carótida común izquierda, como variante anatómica. Ateromatosis aórtica calcificada. Tenue patrón de atenuación en mosaico bilateral, con signos de atrapamiento aéreo de predominio en los lóbulos inferiores. Atelectasias subsegmentarias bibasales, mayores a izquierda. No se observa focos de condensación ni nódulos pulmonares sospechosos. Imágenes aisladas de enfisema centrolobulillar. Bandas atelectásicas segmentarias bibasales. No se observa derrame pleural ni pericárdico. Corazón de tamaño normal. No se observa lesiones óseas torácicas destructivas.
IMPRESIÓN DIAGNÓSTICA: Signos tomográficos de enfermedad de la vía aérea. Atelectasias bibasales. Ateromatosis aórtica.